TC DE TÓRAX
ANTECEDENTES: Sepsis. Obs neumonía.
HALLAZGOS: Tráquea y bronquios permeables. Impactaciones mucosas en el lóbulo inferior izquierdo. No se identifican focos de condensación u otros signos inflamatorios del parénquima. Superficies pleurales normales. Aorta torácica y arteria pulmonar de calibre conservado. Vía venosa en vena cava superior. Corazón de tamaño normal. Linfonodos hiliares y mediastínicos sin alteraciones. Estructura ósea sin lesiones destructivas o infiltrativas.
IMPRESIÓN: Examen sin hallazgos sugerentes de un compromiso infeccioso en el tórax.